Hallazgos: Vía aérea principal permeable. No se observa focos de condensación. Nódulo sólido de 3 mm en el segmento apicoposterior de lóbulo superior izquierdo (54). Tenues densidades micronodulares en vidrio esmerilado periféricas en los lóbulos superiores, posiblemente bronquiolitis respiratoria en relación con hábito tabáquico. Trazas de enfisema centrolobulillar. Bandas atelectásicas en língula y lóbulo medio. Tenue vidrio esmerilado periférico pulmonar bibasal que prácticamente desaparece en adquisición en prono. No se observa derrame pleural. Grandes vasos mediastínicos de calibre conservado. Placas de ateroma calcificadas parietales aórticas y en troncos supraaórticos. Corazón de tamaño normal. No se observa derrame pericárdico. Linfonodos mediastínicos menores de 10 mm. Nódulo con densidad tejido adiposo bien delimitado de 10 mm en el tejido mamario derecho. Sin lesiones óseas de carácter agresivo.
Impresión diagnóstica: Ateromatosis aórtica. Nódulo de estirpe lipomatosa mamario derecho, posiblemente lipoma.